Informe de TC de tórax
Hallazgos: Examen técnicamente adecuado, se opacifican suficientemente la arteria pulmonar y sus ramas. No se observan defectos de llene en el tronco de la arteria pulmonar ni en sus ramas segmentarias sugerentes de trombos. Tronco de la arteria pulmonar mide 23 mm de calibre. Corazón de tamaño normal, con relación VD/VI < 1. Sin derrame pericárdico. Vía aérea principal permeable, de paredes engrosadas sin cambios. Han aparecido algunas opacidades parenquimatosas en vidrio esmerilado bilaterales. Se mantienen sin cambios la atelectasia redondeada de la língula y el enfisema pulmonar. Persiste el lóbulo inferior derecho parcialmente atelectasiado, agregándose actualmente un componente de condensación parenquimatosa. Han disminuido el derrame pleural y neumotórax derechos, con presencia tubo pleural intercostal derecho bien situado. Leve derrame pleural izquierdo y placas pleurales bilaterales sin variaciones significativas. Grandes vasos mesentéricos permeables y de calibre normal. Placas de ateroma aortocoronarias sin cambios. No se observan linfonodos mediastínicos aumentado de tamaño. Hallazgos en tiroides, hígado y vesícula descritos en el estudio previo, no presentan cambios significativos.
Impresión diagnóstica: Examen sin evidencias de tromboembolismo pulmonar. Disminución del hidroneumotórax derecho, actualmente de leve a moderada cuantía. Se mantiene la atelectasia parcial del LID, actualmente agregándose condensación parcial del mismo lóbulo. Restantes hallazgos previamente descritos no muestran variaciones relevantes que consignar.